TC de tórax
Descripción de hallazgos: Vía aérea principal permeable. No se observa imágenes de condensación. Pequeños nódulos pulmonares menores de 4 mm, derechos, estables desde 2010 y algunos nodulares pulmonares izquierdos, calcificados, benignos. No se observa derrame pleural ni neumotórax. Grandes vasos mediastínicos de trayecto y calibre normales. Corazón de tamaño normal. No se observa linfonodos mediastínicos mayores de 10 mm.
Impresión: Nódulos pulmonares derechos, estables desde 2010.